Hallazgos:
Árbol traqueo bronquial principal permeable. No se observan focos de condensación pulmonar. Las estructuras vasculares mediastínicas no presentan alteraciones. No se observa linfonodos mediastínicos aumentados de tamaño. Cámaras cardíacas de tamaño normal. No se observa derrame pleural.